Tomografía computada de tórax

Hallazgos:
Árbol traqueo-bronquial principal permeable. Ascenso del hemidiafragma derecho. Disminución del tamaño del nódulo pulmonar paracisural derecho (imagen 115), actualmente mide 23 (antes 27 mm). Los restantes nódulos y masas pulmonares muestran en su mayoría leve aumento de tamaño, a modo de ejemplo nódulo en língula ( imagen 190) mide 14mm (antes 11 mm), en lóbulo inferior derecho (imagen 146) mide 43 mm (antes 41 mm) y nódulo en lóbulo superior izquierdo (imagen 72) mide 20 mm (antes de 18 mm). Además, han aparecido al menos dos nódulos pulmonares, uno de 7 mm en el segmento basal medial del lóbulo inferior derecho (imagen 190) y otro de 5 mm en el segmento basal posterior del lóbulo inferior izquierdo (imagen 245). Pericardio sin alteraciones. Corazón de tamaño normal. Ateromatosis cálcica coronaria. Aorta y vena cava superior permeables, de calibre y trayecto habitual. Placas ateromatosas mixtas y calcificadas en aorta y vasos supraaórticos, destacando en particular una gran placa hipodensa en aorta descendente. Trombosis antigua de las venas yugular interna y braquiocefálica izquierdas. No se identifica linfonodos mediastínicos aumentados de tamaño. Esqueleto torácico sin lesiones agresivas. Cambios degenerativos en columna tóraco-lumbar, con leve disminución de altura del cuerpo vertebral de D7. Puentes óseos costales derechos. Reservorio de quimioterapia en región pectoral derecha con catéter con extremo distal en vena cava superior.

Impresión diagnóstica:
Implantes secundarios, en su mayoría de leve mayor tamaño con respecto a estudio previo. Aparición de nuevos nódulos pulmonares. Ateromatosis aorto-coronaria y de vasos supraaórticos. Trombosis crónica de las venas yugular interna y braquio-cefálica izquierdas. Resto del examen sin cambios significativos.